TC de tórax

Descripción de hallazgos:
Árbol traqueo-bronquial principal permeable. Pulmones adecuadamente insuflados, sin imágenes de condensación. No se observa derrame ni neumotórax. Grandes vasos mediastínicos de trayecto y calibre normales. Corazón de tamaño normal. No se observan linfonodos mediastínicos aumentados de tamaño. Se observa un linfonodo subcarinal de tamaño conservado con calcificación parcial. Esqueleto torácico sin lesiones traumáticas ni sustitutivas.

Impresión:
Examen sin hallazgos patológicos.